TC de tórax
Descripción de hallazgos: Se ha instalado un drenaje pleural posterolateral derecho, con extremo distal del catéter en el aspecto lateral basal de la cavidad pleural. Ha disminuido significativamente el derrame pleural derecho, siendo actualmente de mínima cuantía con algunos pequeños lóculos en la cisura mayor de 12 mm de espesor. Leve neumotórax derecho apical y anterior. Persiste el extenso engrosamiento pleural liso y realce difuso de las hojas pleurales, sin identificar áreas nodulares, masas o calcificaciones. Este engrosamiento pulmonar impresiona ser de mayor espesor hacia la región apical. Reexpansión parcial del campo pulmonar derecho, el cual muestra menor volumen comparativamente con el izquierdo. Hiperinsuflación probablemente compensatoria del pulmón izquierdo. Pequeñas imágenes nodulares subpleurales en región apical y en relación a las cisuras de hasta 6 mm. Atelectasias subsegmentaria del lóbulo superior derecho. No se identifican masas pulmonares ni adenopatías sospechosas. Árbol traqueobronquial principal permeable. Grandes vasos mediastínicos de calibre y trayecto conservado. Arteria pulmonar de calibre normal. Corazón de tamaño normal. Pericardio fino, sin derrame. Esqueleto torácico sin lesiones destructivas.
Impresión: Engrosamiento pleural liso difuso sugerente de un proceso inflamatorio crónico. Considerar dentro de las posibilidades TBC pleural. Significativa disminución del derrame pleural derecho, siendo actualmente mínimo y con pequeños lóculos pericisurales. Leve neumotórax derecho.